TOMOGRAFÍA COMPUTADA DE TÓRAX
ANTECEDENTES: Sarcoidosis pulmonar. Control. No se cuenta con estudios previos para comparar.
HALLAZGOS: Tráquea y bronquios permeables. No se observan focos de condensación o nódulos mayores de 3 mm. No se observan micronódulos pulmonares. Cambios quirúrgicos y suturas en la base pulmonar derecha. Superficies pleurales sin engrosamientos o derrame. Aorta torácica y arteria pulmonar de calibre conservado. Incidentalmente se observa una dilatación del seno de Valsalva, aparentemente el derecho que se proyecta al VD. Corazón de tamaño normal. No se observan adenopatías hiliares o mediastínicas. Estructura ósea sin lesiones destructivas o infiltrativas.
IMPRESIÓN: Examen sin hallazgos sugerentes de sarcoidosis en este control. Aneurisma del seno de Valsalva derecho.